TC de tórax

Descripción de hallazgos:
Árbol tráqueo-bronquial principal permeable. No se observa colapso en cortes dinámicos en espiración. Grandes vasos mediastínicos de trayecto y calibre normal. Pulmones bien insuflados, sin imágenes de condensación. Nodulo calcificado de 4 mm en el LSI. No se observa derrame pleural. No se observa linfonodos mediastínicos aumentados de tamaño. Corazón de tamaño normal.

Impresión:
Examen sin hallazgos patológicos.